Informe de TC de tórax

Hallazgos:
Árbol traqueo bronquial principal permeable. No se observan imágenes de condensación ni nódulos de aspecto sospechoso. Superficies pleurales y pericardio sin alteraciones. Corazón de tamaño normal. Grandes vasos mediastínicos de calibre y trayecto habituales. No se observan linfonodos mediastínicos mayores a 10 mm. Esqueleto torácico sin lesiones infiltrativas.

Impresión diagnóstica:
Examen sin evidencias de diseminación torácica de primario conocido.